TOMOGRAFÍA COMPUTADA DE TÓRAX
DESCRIPCIÓN DE HALLAZGOS: Árbol tráqueo-bronquial principal permeable. Grandes vasos mediastínicos de trayecto y calibre normal. Pulmones bien insuflados, sin sombras de condensación. Pequeños nódulos no mayores de 3 mm. ubicados en ambos lóbulos superiores y uno en el lóbulo inferior izquierdo, en el interior del lúmen de los bronquios correspondientes y que impresionan corresponder a impactación mucosa. Se identifican a lo menos 4 quistes en pulmonares el mayor de 10 mm de diámetro No se observa derrame pleural. Corazón de tamaño normal. Linfonodos mediastínicos de tamaño normal.
IMPRESIÓN: Leve enfisema. Pequeños nódulos que corresponden a impactación mucosa de la vía aérea distal.